DESCRIPCIÓN DE HALLAZGOS:
Árbol traqueo-bronquial principal permeable. No se observa imágenes de condensación ni nódulos mayores de 4 mm. Material de sutura en la periferia del lóbulo superior derecho. Superficies pleurales sin alteraciones, sin derrame. Pericardio fino. Corazón de tamaño normal. Grandes vasos mediastínicos de trayecto y calibre conservados. No se observa linfonodos mediastínicos aumentados de tamaño. Reservorio de quimioterapia sobre el músculo pectoral mayor derecho con catéter con extremo distal en vena cava superior. Esqueleto torácico sin lesiones traumáticas ni infiltrativas.

IMPRESIÓN:
Examen sin evidencias de diseminación torácica secundaria.